HALLAZGOS: Tromboembolismo pulmonar no provocado, estudio etiológico. Se cuenta con Angiotc del 15 de julio de 2019. Hallazgos. Vía aérea principal permeable. Los focos de condensación periféricos bilaterales han disminuido de tamaño, algunos corresponden actualmente a bandas atelectásicas y opacidades en vidrio esmerilado, concordante con la evolución de un infarto - hemorragia pulmonar. También han disminuido de tamaño algunas opacidades de relleno alveolar peribroncovasculares del lóbulo superior derecho. Ha aparecido leve derrame pleural a izquierda. Enfisema paraseptal leve y centroacinar moderado. Ya no son visibles los trombos de la bifurcación pulmonar y han disminuido de tamaño los de las ramas lobares. Los trombos de las ramas segmentarias y subsegmentarias persisten similares. El tronco arteria pulmonar en este estudio mide 30 mm. Dilatación de las cámaras cardíacas derechas, sin cambios. No se observa derrame pericárdico. Calcificaciones en arterias coronarias. Leve disminución de altura de la plataforma superior de cuerpos vertebrales T5-T6, de aspecto degenerativo. No se observan lesiones óseas infiltrativas. Linfonodos de tamaño normal. Calcificaciones parietales aórticas y en troncos supraaórticos.